HALLAZGOS: Árbol traqueo-bronquial principal permeable. Pulmones adecuadamente insuflados, sin imágenes de condensación. Nódulo pulmonar sólido en el segmento posterior del LSD, mide 3 mm (imagen 167), Nódulo subpleural de 2 mm en el segmento anterior del LSD (imagen 163), nódulo sólido de 5 mm en el segmento basal anterior del LID (imagen 280). Imágenes calcificadas en el segmento lateral del lóbulo medio, benignas. Engrosamiento septal liso bilateral, de predominio basal. Superficies pleurales y pericardio sin alteraciones. Corazón de tamaño normal. Vasos mediastínicos de trayecto normal, permeables. Calcificaciones en la aorta, coronarias y vasos supraórticos. No se observa linfonodos mediastínicos aumentados de tamaño. Esqueleto torácico sin lesiones destructivas. Nódulo tiroideo derecho hipodenso de 11 mm.
IMPRESIÓN: Nódulos pulmonares derechos de naturaleza indeterminada. Ateromatosis aortocoronaria y de vasos supraórticos. Nódulo tiroideo derecho. Engrosamiento septal bilateral sugerente de edema pulmonar.